Tomografía computada de tórax

Hallazgos:
Tráquea y bronquios principales permeables y de calibre normal. No se observan focos de condensación ni nódulos. Tenues opacidades en vidrio esmerilado en el lóbulo superior derecho, aisladas, una de ellas en relación al tubo de drenaje pleural, cuyo extremo se ubica a la altura del ápice del hemitórax. Discreto neumotórax derecho residual. En las regiones superiores de ambos pulmones no observo lesiones quísticas. Grandes vasos de configuración y calibre conservado. Corazón de tamaño normal. Linfonodos hiliares y mediastínicos de tamaño y estructura conservada.

Impresión:
Neumotórax derecho en tratamiento Mínimo neumotórax residual.